Descripción de hallazgos: By pass desde aorta ascendente hacia aorta descendente, sin evidencias actuales de filtración de medio de contraste a través de la anastomosis. Extremo distal del muñón aórtico presenta una zona focal de menor calibre, que impresiona corresponde a zona descrita previamente como hematoma o material de sutura. Corazón aumentado de tamaño con hipertrofia ventricular izquierda y septum interventricular de 1.8 cm. Prótesis valvular mitral. En hemitórax izquierdo, entre el segundo al quinto arco costal se observa masa de densidad heterogénea, que no realza tras la administración de contraste, con área espontáneamente densa sugerente de contenido hemático, sin evidencias de extravasación del medio de contraste, mide 120 x 110 x 80 mm , ejerce efecto de masa sobre el parénquima pulmonar adyacente desplazando y comprimiendo hacia medial parte del lóbulo superior izquierdo. Árbol traqueo-bronquial principal permeable. Densidades lineales basales izquierdas, de aspecto atelectásico. No se observan linfonodos mediastínicos aumentados de tamaño. Suturas metálicas de esternotomía. Incidentalmente en cortes abdominales se observa menor calibre de aorta infrarrenal con un diámetro de hasta 11 mm.
Impresión diagnóstica: Gran masa de la pared toráxico izquierda que impresiona corresponder a un gran hematoma sin signos de sangrado activo, sin poder descartar proceso neoplásico subyacente. By pass aórtico, sin evidencias actuales de filtración. Corazón aumentado de tamaño con hipertrofia ventricular izquierda. Densidades lineales basales izquierdas, de aspecto atelectásico